TOMOGRAFÍA COMPUTADA DE TÓRAX

HALLAZGOS:
Tráquea y bronquios principales permeables. Persiste escaso retículo en los segmentos posteriores de los lóbulos inferiores, sin variaciones, pueden corresponder a cambios post actínicos. No se han agregado lesiones nodulares pulmonares ni áreas de condensación. Sin evidencias de derrame pleural. Corazón de tamaño normal. Arteria pulmonar de calibre conservado. Aorta de calibre y trayecto normales. No se han agregado adenopatías mediastínicas ni axilares. No se observa lesiones óseas. Imagen densa en región axilar izquierda.

IMPRESIÓN DIAGNÓSTICA:
Examen sin evidencias de compromiso por su enfermedad base.